INFORME DE TC DE TÓRAX
HALLAZGOS: Árbol traqueobronquial permeable. Pulmones sin imágenes de condensación ni nódulos sospechosos. Superficies pleurales y pericardio sin alteraciones. Grandes vasos mediastínicos de calibre conservado. Corazón de tamaño normal. No se observan linfonodos mediastínicos aumentados de tamaño. No se observan lesiones óseas destructivas en el esqueleto torácico.
IMPRESIÓN: Sin hallazgos patológicos.